Hallazgos: Examen con limitaciones por artefacto de movimiento respiratorio. Traquea y bronquios principales permeables, sin imágenes endoluminales. Nódulo de 4 mm en el segmento lateral del lóbulo medio. Finas bandas atelectásicas en lóbulo medio y lingula. No observo masas pulmonares. No observo derrame pleural ni pericárdico. Corazón de tamaño normal. La aorta torácica presenta un diámetro de 5.2 cm en segmento ascendente, segmento descendente de calibre normal. El esófago torácico presenta un engrosamiento concéntrico de su mitad inferior. Calcificaciones aórticas y coronarias. No observo ganglios mediastínicos mayores de 10 mm.
Impresión: Engrosamiento parietal largo del esófago, se sugiere estudiar con método directo. Dilatación de la aorta ascendente.